Antecedentes clínicos:
Enfisema pulmonar. Nódulos pulmonares. Control. Se compara con tomografía de diciembre de 2018.

Hallazgos:
Tráquea y bronquios permeables. Enfisema pulmonar de predominio centrolobulillar sin cambios. Persisten los pequeños nódulos pulmonares descritos previamente sin variaciones de morfología ni tamaño. No se observan nódulos sospechosos. Superficies pleurales normales. Aorta torácica y arteria pulmonar de calibre conservado. Corazón de tamaño normal. Linfonodos hiliares y mediastínicos sin alteraciones. Bocio leve. Estructura ósea sin lesiones.

Impresión:
Enfisema pulmonar. Pequeños nódulos pulmonares sin cambios.